TC de tórax

Hallazgos:
Se logra adecuada opacificación de arteria pulmonar y sus ramas segmentarias. No se observan defectos de llene sugerentes de trombos. Arteria pulmonar a nivel de la bifurcación de calibre normal (27 mm). Cámaras cardiacas de tamaño normal, con relación VD/VI menor a 1, sin desviación septal. Calcificaciones de los planos valvulares. Grandes vasos mediastínicos de trayecto y calibre normal. Árbol tráqueo-bronquial principal permeable. Pulmones regularmente insuflados, sin imágenes de condensación. Atelectasias subsegmentarias bibasales. No se observa derrame pleural. Linfonodos pretraqueales, carinales mediastínicos aumentados de tamaño, midiendo hasta 13 mm de dametro menor. Hernia hiatal. Importantes cambios degenerativos asociados a acentuación de la cifosis dorsal.

Impresión:
Examen negativo para tromboembolismo pulmonar. Atelectasias subsegmentarias bibasales. Pequeñas adenopatías mediastínicas. Hernia hiatal.